TC de tórax
Hallazgos: Tráquea y bronquios permeables. Traqueocele. Derrame pleural leve a derecha y laminar a izquierda. Condensación y atelectasia en lóbulos inferiores. Ascenso del hemidiafragma derecho. No se observan nódulos pulmonares sospechosos. Grandes vasos del mediastino de trayecto y calibre conservado. Corazón de tamaño normal. Prótesis valvular aórtica. Linfonodos mediastínicos e hiliares de tamaño normal, algunos de ellos calcificados. Suturas metálicas esternales.
Impresión diagnóstica: Derrame pleural bilateral mayor a derecha y atelectasia en los lóbulos inferiores asociada al derrame.